Tomografía computada de tórax
Hallazgos: Se logra una adecuada opacificación de grandes vasos. Se observan múltiples calcificaciones parietales de la aorta. En la aorta descendente proximal, aproximadamente a 5 cm de la emergencia de la arteria subclavia izquierda, se observa un hematoma de 1,8 cm de espesor máximo y una extensión de 6 cm; en relación a dos salientes de perfil de la columna de contraste, compatibles con ulceras penetrantes. Tronco de la arteria pulmonar de calibre dentro de rangos normales. Arteria pulmonar sin alteraciones. Corazón de tamaño normal. Pulmones bien insuflados. Árbol traqueo bronquial principal permeable. No se observa derrame pleural. No se observa derrame pericardico
Impresión diagnóstica: Ulcera penetrante de aorta descendente proximal.